TC de tórax
Descripción de hallazgos: Tráquea y árbol bronquial principal sin alteraciones. Pulmones hipoinsuflados. No se identifican imágenes de condensación ni nódulos pulmonares. No hay derrame pleural ni neumotórax. Corazón de tamaño normal. Sin derrame pericárdico. Aorta torácica, arteria pulmonar y troncos supraaórticos de calibre normales y permeables. Estructuras mediastínicas de configuración normal. No se identifica linfoadenopatías.
Impresión: Tomografía computada de tórax sin hallazgos de significado patológico.